DESCRIPCIÓN DE HALLAZGOS: Vía aérea principal permeable. No se observa foco de condensación ni nódulos sospechosos. Atelectasias subsegmentarias bibasales y del lóbulo medio. Derrame pleural laminar bilateral. Cardiomegalia a expensas de cavidades izquierdas. Dilatación de la aorta ascendente de hasta 40 mm. Ateromatosis aórtica y de vasos supraaórticos. No se observa adenopatías mediastínicas. Aumento de tamaño del lóbulo tiroideo derecho , con una calcificación gruesa. Esófago con sonda enteral avanzada hacia el abdomen. Fracturas del arco anterior de tercera y cuarta costillas izquierdas, con impactación de los fragmentos del cuarto arco.
IMPRESIÓN: Derrame pleural laminar bilateral. Dilatación de la aorta ascendente, con ateromatosis aórtica. Bocio. Fracturas costales izquierdas de aspecto reciente.